Hallazgos:
Árbol tráqueo-bronquial principal permeable. Grandes vasos mediastínicos de trayecto y calibre conservado. Placa cálcica aislada a nivel del arco aórtico. Pulmones adecuadamente insuflados, con imágenes lineales biapicales de aspecto cicatricial. Pequeña opacidad en vidrio esmerilado en el segmento basal-lateral del lóbulo inferior derecho de 1,4 cm, de características inespecíficas. No se observa imágenes de condensación ni nódulos pulmonares mayores a 3 mm. No se observa linfonodos mediastínicos aumentados de tamaño. No se observa derrame pleural ni neumotórax. Corazón de tamaño normal. No se observa derrame pericárdico. Pequeña hernia de Bochdalek a izquierda con contenido adiposo. Espondilosis multisegmentaria.

Impresión:
Examen sin evidencias de infección por germen oportunista. Cicatrices pulmonares biapicales. Pequeña opacidad en vidrio esmerilado periférica de características inespecíficas.